INFORME DE TC DE TÓRAX
HALLAZGOS: Tráquea y bronquios permeables y de calibre normal. Engrosamiento de paredes bronquiales en las regiones centrales compatible con cambios inflamatorios. Enfisema pulmonar de predominio centrolobulillar mayor en las regiones superiores de ambos pulmones. En ambos lados se observan opacidades en vidrio esmerilado de distribución central y periférica, parcheada, asociado a algunas opacidades nodulares centrolobulillares especialmente visibles en el lóbulo superior derecho y lóbulo medio. No se observan focos de condensación. Superficies pleurales normales. Grandes vasos de configuración y calibre conservado. Ateromatosis aórtica y de arterias coronarias. Corazón de tamaño normal. No se observa linfonodos hiliares o mediastínicos mayores de 1 cm.
IMPRESIÓN: Enfisema pulmonar. Las opacidades en vidrio esmerilado y nodulares centrolobulillares visibles sugieren un compromiso infeccioso sobreagregado. Se sugiere controlar.